Informe de TC de tórax

Hallazgos:
Examen limitado por artefactos de movimiento lo que impide una adecuada visualización de ramas subsegmentarias. Se obtiene una adecuada opacificación de la arteria pulmonar y sus ramas, no se observan imágenes endoluminales sugerentes de trombosis. Tronco de arteria pulmonar de calibre normal (2,7 cm) Árbol tráqueo-bronquial principal permeable. Grandes vasos mediastínicos de trayecto y calibre normal. Pulmones bien insuflados, sin imágenes de condensación. No se observa derrame pleural. No se observa linfonodos mediastínicos aumentados de tamaño. Corazón de tamaño normal. No se observa derrame pericárdico. Segmentos visibles del hígado con disminución de la atenuación en forma difusa. En relación a la glándula suprarrenal derecha se observa parcialmente nódulo redondeado de 1,7 cm, con densidad de -87 UH, compatible con mielolipoma. Aumento de la densidad del tejido adiposo en relación al polo superior del riñón derecho.

Impresión:
Examen negativo para TEP. Probable mielolipoma suprarrenal derecho. Esteatosis hepática difusa Aumento de la densidad del tejido adiposo en relación al polo superior del riñón derecho, de estimarse necesario se sugiere complementar estudio con TC de abdomen y pelvis contraste.